Informe de TC de tórax
Descripción de hallazgos: Árbol tráqueo bronquial principal permeable. Las imágenes de reticulado y bronquiectasias han evolucionado a franca panalización de distribución en parche, mayor en las bases, particularmente a derecha. Se ha resuelto las opacidades en vidrio esmerilado visualizadas previamente. No se observan focos de condensación, micronódulos o signos sugerentes de atrapamiento aéreo. En campo pulmonar derecho se observa 2 nódulos de 4 mm, sin cambios respecto a tomografía previa. En ápice pulmonar derecho, en su aspecto posterior, se observa engrosamiento focal pleural localizado, de aspecto similar a tomografía previa, sin cambios. Resto de superficies pleurales sin alteraciones. Pericardio sin alteraciones evidentes. Corazón de tamaño aumentado. Se observa dilatación de la arteria pulmonar, mide 32 mm a nivel del tronco. Resto de vasos mediastínicos de trayecto y calibre conservados. Ateromatosis aortocoronaria. Adenopatías mediastínicas aumentadas de tamaño, de aspecto similar a estudio previo. Nódulos tiroideos bilaterales, sin cambios. Esqueleto óseo sin lesiones infiltrativas. Aplastamiento vertebral de T12 ya descrito, sin cambios.
Impresión diagnóstica: Hallazgos compatibles con enfermedad pulmonar intersticial de predominio fibroso, con patrón de UIP. Aumento de calibre de la arteria pulmonar.